Informe de TC de tórax

Descripción de hallazgos:
Estudio con artefacto de movimiento respiratorio. Árbol traqueo-bronquial principal permeable. Engrosamiento de paredes bronquiales en el pulmón izquierdo, con impactaciones mucosas de la vía aérea distal y escasos nodulillos centrolobulillares. No se observa focos de condensación ni nódulos sospechosos. Atelectasia parcial retráctil del lóbulo superior izquierdo, con engrosamiento pleural y atelectasias lingulares subsegmentarias. Menor densidad del parénquima pulmonar izquierdo, con menor número de estructuras vasculares. Atelectasia basal izquierda asociado a leve derrame pleural izquierdo. Corazón aumentado de tamaño. Grandes vasos mediastínicos de calibre y trayecto normal. Ambas coronarias y aorta con calcificaciones, placa de aspecto vulnerable en aorta descendente No se observa linfonodos mediastínicos aumentados de tamaño. Aumento de volumen y densidad de la porción visible del músculo esternocleidomastoideo izquierdo, con leve aumento de densidad del tejido adiposo circundante, desplaza la vena yugular externa hacia lateral, la que se encuentra permeable. Quistes renales bilaterales de aspecto simple, el mayor a derecha de 65 mm.

Impresión diagnóstica:
Aumento de volumen de tercio inferior de esternocleidomastoideo, mejor caracterizado en tomografía computada de cuello contemporánea. Derrame pleural izquierdo leve y atelectasia basal izquierda. Atelectasia cicatricial parcial del lóbulo superior izquierdo. Signos de bronquiolitis constrictiva a izquierda. Ateromatosis aorto - coronaria. Quistes renales bilaterales Bosniak 1.